DESCRIPCIÓN DE HALLAZGOS:
Árbol traqueo-bronquial principal permeable. Pulmones sin imágenes de condensación ni nódulos evidentes. Opacidad focal en vidrio esmerilado en el lóbulo superior derecho, de aproximadamente 8 mm, bordes mal definidos Hemidiafragma izquierdo ascendido por esplenomegalia. Grandes vasos mediastínicos de trayecto y calibre normal. Adenopatías en mediastino medio, prevascular, paracardiacas, retrocrurales y de cadenas mamarias internas, de hasta 12 mm de diámetro. Adenopatías hiliares bilaterales, las mayores a derecha de hasta 16 mm de diámetro. Adenopatías axilares bilaterales. Corazón de tamaño normal. Superficies pleurales y pericárdicas sin alteraciones. No se observa derrame pleural.

IMPRESIÓN:
Esplenomegalia y adenopatías axilares y mediastinicas . Opacidad focal en vidrio esmerilado de naturaleza indeterminada en el lóbulo superior derecho.